TC de tórax
Hallazgos: Adecuada opacificación con el medio de contraste de la arteria pulmonar y sus ramas. Estenosis de la arteria lobar inferior derecha. No hay defectos de llene centrales. Hay defectos lineales intraluminales en ramas segmentarias basales posterior, medial y anterior del LID, anterior del LSD y en lobar del LM. El tronco de la arteria pulmonar mide 34 mm. Aorta de calibre y trayecto normal. no hay hipertrofia de sus ramas bronquiales. Corazón de tamaño normal. Relación VD/VI mayor de 1. Reflujo de contraste a venas hepaticas. El árbol traqueo bronquial principal se observa permeable. Nódulo calcificado de 3 mm de diámetro en el segmento apical del lóbulo superior derecho. Banda densa en segmento basal posterior del LID sugerente de secuela de infarto. Atenuación homogénea de parénquima pulmonar. No observo linfonodos mediastínicos aumentados de tamaño.
Impresión diagnóstica: Examen sin evidencia de tromboembolismo pulmonar agudo. Estenosis de la arteria lobar inferior derecha y defectos de llene lineales en ramas segmentarias, que representan secuelas de tromboembolismo. Signos de hipertensión pulmonar. Insuficiencia tricuspidea.